Tomografía computada de tórax
Hallazgos: Las fracturas costales en control muestran signos de consolidación avanzada, sin desplazamiento significativos de segmentos. Fractura transversa de la apófisis transversa derecha de T1 sin signos de consolidación. Placa de osteosíntesis en la clavícula derecha. Árbol traqueo-bronquial principal permeable. No se observa focos de condensación ni nódulos sospechosos. No se observa derrame pleural. Corazón de tamaño normal. Superficies pleurales y pericardica sin alteraciones. Grandes vasos mediastínicos de trayecto y calibre conservados. Leve espondilosis dorsal.
Impresión diagnóstica: Fracturas costales bilaterales con signos de consolidación avanzada. Fractura de la apófisis transversa derecha de T1, sin signos de consolidación